TC de tórax

Hallazgos:
Leve ascenso del hemidiafragma izquierdo. Tráquea y bronquios de calibre normal, permeables. Leve engrosamiento bronquial bilateral y algunas imágenes de impactación mucosa. No se identifican lesiones nodulares pulmonares ni áreas de condensación. Opacidad nodular adosada a la cisura en lóbulo medio, que puede corresponder un linfonodo intrapulmonar. Trazas de enfisema pulmonar centrolobulillar. Superficies pleurales sin alteraciones. No se observa derrame pericárdico. Corazón de tamaño normal. Algunas calcificaciones coronarias. Arteria pulmonar de calibre conservado. Aorta torácica de calibre y trayecto normal, con placas de ateroma parcialmente calcificadas. Troncos vasculares supraaórticos elongados. Menor calibre de vena yugular izquierda. No se identifican adenopatías mediastínicas. Pequeñas adenopatías en cadenas mamarias internas de hasta 5 mm. Linfonodos paracardíacos derechos de hasta 5 mm. Osteopenia difusa y cambios degenerativos de la columna dorsal. No se identifican lesiones óseas destructivas categóricas. Lesión fusiforme y de densidad grasa en el espesor del músculo redondo menor derecho de 11 mm.

Impresión:
Pequeñas adenopatías en cadenas mamarias internas, indeterminadas. Trazas de enfisema pulmonar. Ateromatosis aortocoronaria. Lesión de estirpe lipomatosa en el músculo redondo menor derecho.